Informe de TC de tórax
Hallazgos: Árbol traqueo-bronquial principal permeable. Discreta dilatación y distorsión de estructuras bronquiales en el segmento lateral del lóbulo medio y segmento superior y basal anterior del lóbulo inferior derecho, los que se observan disminuidos de volumen. Se observan dos nodulos solidos subpleurales de de 4 mm en los segmentos basal lateral y posterior del lóbulo inferior derechos. Superficies pleurales y pericardio sin alteraciones. Corazón de tamaño normal. Grandes vasos mediastínicos sin alteraciones. Nódulo solido de 14 mm de diámetro en mediastino anterior. Esqueleto torácico sin lesiones.
Impresión diagnóstica: Nodulo solido en mediastino anterior. Puede corresponder a un linfonodo o a lesión de origen tímico. Pequeños nódulos pulmonares de naturaleza indeterminada. Bronquiectasias en los segmentos mencionados